Informe de TC de tórax

Descripción de hallazgos:
Árbol traqueo-bronquial principal permeable. No se observa imágenes de condensación. Nódulo pulmonar sólido completamente calcificado, de 2 mm en el segmento basal posterior del lóbulo inferior derecho (Imagen 195), benigno. No se identifica nódulos sospechosos. Superficies pleurales y pericardio sin alteraciones. Corazón de tamaño normal. Aorta y vena cava superior sin alteraciones, ausencia de representación de la vena yugular interna derecha. La vena subclavia derecha es pequeña en su porción proximal, sin embargo, no se cuenta con una fase venosa de extremidad superior derecha en este estudio. No se observa colaterales venosas. No se observa linfonodos mediastínicos aumentados de tamaño. Esqueleto torácico sin lesiones traumáticas ni infiltrativas evidentes.

Impresión:
Ausencia de representación de la vena yugular interna derecha, sugerente de trombosis crónica. Examen sin evidencias de diseminación secundaria.